HALLAZGOS:
Árbol traqueo-bronquial principal permeable, con secreciones mucosas adheridas a sus paredes. Se observa patrón reticular extenso, de distribución periférica y peribroncovascular bilateral, asociado a bronquiectasias y bronquielectasias por tracción. Nódulo calcificado de 3,5 mm en língula, compatible con granuloma. Superficies pleurales y pericardio sin alteraciones Corazon de tamaño aumentado Aorta de trayecto y calibre normales, con calcificaciones en coronarias, ramas supraaórticas, arco aórtico, segmento descendente e intraabdominal. Tronco de la arteria pulmonar de 31 mm. Resto de los grandes vasos mediastínicos de trayecto y calibre normales Adenopatías prevasculares y paratraqueales de hasta 13 mm de diámetro. Bocio multinodular, con calcificaciones en su espesor. Esqueleto torácico con cambios degenerativos. Sin lesiones traumáticas ni infiltrativas evidentes Lesión esclerótica en cuerpo vertebral T1, de aspecto no agresivo.

IMPRESIÓN DIAGNÓSTICA:
Enfermedad pulmonar difusa fibrosante, compatible con diagnóstico clínico. Aumento tamaño cardiaco. Dilatación del tronco arteria pulmonar Ateromatosis aórtica, de ramas supraaórticas y de arterias coronarias. Bocio multinodular